TC de tórax
Hallazgos: Adecuada opacificación de arteria pulmonar y de ramas principales. Arteria pulmonar y sus ramas lobares y segmentarias permeables, de calibre y trayecto conservados, sin imágenes intraluminales sugerentes de trombos. El tronco de la arteria pulmonar mide 24 mm. Aorta torácica de trayecto y calibre normales. Mínima ateromatosis no calcificada de porción descendente. Cavidades cardíacas de características habituales. La relación VD/VI es menor a 1. No observo linfonodos mediastinicos aumentados de tamaño. Tráquea y bronquios principales permeables. Bandas parenquimatosas y opacidades residuales en ambos vértices pulmonares. Tenues opacidades parenquimatosas periféricas en segmentos dependientes de ambos campos pulmonares, posiblemente atelectasicas. Nódulo calcificado de 3 mm en segmento posterior del LII.
Impresión: Sin evidencia de tromboembolismo pulmonar ni síndrome aortico agudo.